Informe de TC de tórax

Hallazgos:
Arbol tráqueo bronquial principal permeable. Opacidades reticulares finas bilaterales subpleurales asociado a bronquiolectasias por tracción, levemente mayor que en examen previo. No se observan imágenes de condensación ni nódulos. Superficies pleurales y pericardio sin alteraciones. Corazón de tamaño normal. Grandes vasos mediastínicos de trayecto y calibre normal. Linfonodos paratraqueal izquierdo de mayor tamaño con respecto a examen previo. Aumento de tamaño de adenopatías hiliares bilaterales, mayores a derecha. Esqueleto torácico sin lesiones óseas traumáticas ni destructivas.

Impresión diagnóstica:
Linfonodos hiliares y mediastínicos aumentados de tamaño según lo descrito. Enfermedad pulmonar difusa fibrosante con discreta progresión con respecto a examen previo.